Tomografía computada de tórax

Antecedentes:
CA de colon. Se dispone de tomografía de mayor de 1018.

Hallazgos:
Tráquea y bronquios permeables. Cambios fibrosos apicales bilaterales sin variaciones. No se observan focos de condensación ni nódulos mayores de 4 mm. Superficies pleurales normales. Corazón y grandes vasos sin cambios. Linfonodos hiliares y mediastínicos de tamaño normal. Estructura ósea sin lesiones.

Impresión diagnóstica:
Examen sin hallazgos sugerentes de diseminación en el tórax.